Informe de TC de tórax
Hallazgos: Vía aérea central permeable. Aumento de calibre del tronco de la arteria pulmonar, mide 31 mm, sin cambios. Aorta de calibre conservado, con extensas placas de ateromas calcificadas. Corazón de tamaño normal, con calcificaciones en arterias coronarias y plano valvular aórtico. No se observa focos de condensación. Persisten numerosos nódulos pulmonares bilaterales (al menos 10), cuyo tamaño fluctúa entre 2 y 10 mm, algunos nuevos y otros han aumentado de tamaño, por ejemplo, dos nódulos del segmento basal lateral y basal posterior del lóbulo inferior derecho que actualmente miden 10 y 6 mm (previamente 5 y 2 mm). Ha aparecido un nódulo de base pleural de 17 mm en el segmento medial del lóbulo medio. Imágenes de suturas metálicas en el parénquima pulmonar del lóbulo inferior derecho. Engrosamiento pleural derecho difuso de predominio basal asociado a leve derrame pleural. Gran hernia hiatal por deslizamiento. Pequeñas imágenes hipodensas en el lóbulo tiroideo izquierdo. Colelitiasis.
Impresión diagnóstica: Nódulos pulmonares bilaterales, algunos nuevos y otros de mayor tamaño que en examen previo, compatibles con diseminación de enfermedad de base. Engrosamiento pleural y leve derrame pleural a derecha. Leve dilatación del tronco de la arteria pulmonar, sin variaciones respecto a examen previo. Gran hernia hiatal por deslizamiento. Colelitiasis.